Descripción de hallazgos: No se observa imágenes de condensación. Numerosos nódulos pulmonares bilaterales conocidos, sin variaciones de tamaño significativas. Por ejemplo los nódulos sólidos de mayor tamaño se localizan en el lóbulo medio y el lóbulo superior derecho, miden 8 mm y 6 mm respectivamente (imagen 137 e imagen 97). No se han agregado nuevos nódulos mayores de 3 mm. Atelectasias subsegmentarias lineales bibasales sin cambios. Superficies pleurales y pericardio sin alteraciones. Corazón de tamaño normal. Dilatación de la aorta ascendente conocida de hasta 40 mm sin variación significativa en su diámetro mayor. Resto de los grandes vasos mediastínicos de trayecto y calibre normales. Ateromatosis cálcica aorto-coronaria. No se observa linfonodos mediastínicos aumentados de tamaño. Esqueleto torácico sin lesiones líticas. Acuñamiento anterior del cuerpo vertebral de T11, agregándose en control actual similares cambios en cuerpo de T4. Vena yugular interna derecha, sin llene tras el curso de contraste posiblemente por trombosis crónica, sin cambios. Reservorio de quimioterapia región pectoral izquierda, con extremo distal del catéter en vena cava superior.
Impresión diagnóstica: Nódulos pulmonares bilaterales estables. Dilatación de la aorta ascendente, sin cambios. Ateromatosis aorto-coronaria. Signos de trombosis crónica yugular derecha. Fracturas degenerativas de los cuerpos vertebrales de T11 y T4, esta última no presente en estudio previo.